Hallazgos:
Árbol traqueo-bronquial principal permeable. Atelectasias lineales en el lóbulo inferior izquierdo. Mínimo enfisema centrolobulillar Nódulo de base pleural de 5 mm de diámetro en región paravertebral derecha (imagen 149) Pequeños nódulos calcificados bilaterales, de aspecto benigno. Superficies pleurales y pericardio sin alteraciones. Corazón de tamaño aumentado. Grandes vasos mediastínicos de trayecto y calibre normales. Como variante anatómica, se observa la arteria carótida primitiva izquierda originándose desde el tronco arterial braquiocefálico derecho. Placas ateromatosas calcificadas aórticas, coronarias y de vasos supra-aórticos. No se observan linfonodos mediastínicos aumentados de tamaño. Esqueleto torácico con espondilosis dorsal y lesiones degenerativas multisegmentarias. No se observan lesiones traumáticas ni infiltrativas. Esófago dilatado y pequeña hernia hiatal por deslizamiento. Clips metálicos en lecho vesicular hepático y elementos metálicos de sutura infradiafragmáticoss izquierdos.

Impresión diagnóstica:
Enfisema pulmonar mínimo. Ateromatosis aórtica, coronaria y de vasos supra-aórticos Leve dilatación esofágica.